Hallazgos: Árbol tráqueo-bronquial principal permeable. Secreciones mucosas en el lumen traqueal. Pulmones bien insuflados, sin imágenes de condensación. Se observa al menos 7 nódulos sólidos de hasta 5 mm en el segmento lateral del lóbulo medio, segmentos del lóbulo superior derecho, segmentos superior-anterior-lateral del lóbulo inferior derecho y del segmento lingular superior, los que no muestran cambios en relación a estudio previo, la gran mayoría de ubicación subpleural. No se observa derrame pleural. No se observa linfonodos mediastínicos aumentados de tamaño. Corazón de tamaño normal. Grandes vasos mediastínicos de trayecto y calibre normal.
Impresión: Control de nódulos pulmonares bilaterales, sin cambios significativos con respecto a examen previo.